Hallazgos:
El árbol tráqueo bronquial principal se observa permeable. Insuflación pulmonar adecuada. No se observa focos de condensación. El pericardio se observa de grosor normal en los segmentos visibles. Su visión se interrumpe en la zona del surco atrio ventricular derecho. La aurícula derecha ha disminuido su diámetro en relación a control previo. El tronco de la arteria pulmonar se observa de calibre normal. No se observa defectos de llene sugerentes de trombo.